TC de tórax
Descripción de hallazgos: En el territorio vascular pulmonar no se observa defectos de llene que sugieran tromboembolismo. El tronco de la arteria pulmonar mide 28 mm. Corazón de tamaño normal. La relación ventrículo derecho - ventrículo izquierdo es menor de 1. Gruesas calcificaciones en el anillo de la válvula mitral. Aorta torácica de calibre conservado, con placas de ateroma parietales. Linfonodos mediastínicos e hiliares bilaterales aumentados de tamaño, de hasta 15 mm. Tráquea y bronquios permeables. Leve engrosamiento bronquial bilateral. Numerosos nódulos pulmonares bilaterales, que miden entre 3 y 15 mm, compatibles con implantes secundarios. En la língula se observa una masa de 6 x 5,4 cm, con broncograma aéreo, asociada a atelectasia del segmento lingular. Imagen de aspecto infiltrativo en la región hiliar izquierda, adyacente a la masa previamente descrita. Leve derrame pleural izquierdo. No se observa lesiones óseas destructivas.
Impresión: Examen negativo para tromboembolismo pulmonar. Masa pulmonar izquierda lingular de aspecto neoplásico. Numerosos nódulos pulmonares bilaterales, compatibles con metástasis. Adenopatías hiliares y mediastínicas. Leve derrame pleural izquierdo.